HALLAZGOS:
Examen técnicamente adecuado, con buena opacificación de la arteria pulmonar y sus ramas. No se observan defectos de llene endovasculares en el árbol arterial pulmonar compatibles con trombos. Tronco de la arteria pulmonar de 21 mm de diámetro. Relación VD/VI < 1. Ambos valores en rango normal. Grandes vasos mediastínicos sin alteraciones. Linfonodos mediastínicos de tamaño normal. Corazón levemente aumentado de tamaño. Múltiples placas ateromatosas calcificadas en arco aortico, aorta torácica descendente y abdominal. Superficies pleurales y pericardio sin alteraciones. Árbol traqueo-bronquial principal permeable. Pulmones adecuadamente insuflados, sin imágenes de condensación ni nódulos. Leve engrosamiento de las paredes de los bronqios segmentarios de aspecto inflamatorio-infeccioso. Cambios degenerativos multisegmentarios de columna torácica.

IMPRESIÓN:
Examen negativo para tromboembolismo pulmonar. Leve engrosamiento de las paredes de los bronqios segmentarios de aspecto inflamatorio-infeccioso. Ateromatosis calcica de la aorta.